Tomografía computada de tórax

Hallazgos:
Vía aérea principal permeable. No se observa focos de condensación ni nódulos pulmonares mayores de 4 mm. Pequeños nodulillos de 2 mm en el lóbulo inferior derecho. Imágenes aisladas enfisema paraseptal. No se observa derrame pleural. Grandes vasos del mediastino permeables y de calibre conservado. Corazón de tamaño normal. No se observa derrame pericárdico. Linfonodos mediastínicos de tamaño normal. No se observa adenopatías hiliares ni axilares. Esqueleto torácico sin lesiones infiltrativas. Incidentalmente, se observa aneurismática del tronco celíaco.

Impresión:
Sin evidencias de diseminación secundaria torácica. Mínimo enfisema pulmonar. Dilatación aneurismática del tronco celíaco.